DESCRIPCIÓN DE HALLAZGOS:
Vía aérea principal permeable , engrosamiento bronquial difuso e impactaciones mucosas distales, bronquiectasias cilíndricas aisladas. Pulmones hipo insuflados. Algunas atelectasias en lóbulos inferiores. Enfisema centrolobulillar en trazas. No se observan focos de condensación ni nódulos sospechosos. Superficies pleurales y pericardio sin alteraciones. Grandes vasos mediastínicos de tamaño conservado. Corazón de tamaño aumentado. Ateromatosis coronaria y aórtica. Múltiples ganglios mediastínicos calcificados. Fracturas por aplastamiento de cuerpos vertebrales dorsales (al menos 3). Nódulos tiroideos bilaterales bilaterales.

IMPRESIÓN:
Enfermedad la vía aérea caracterizada por engrosamiento parietal, impactación mucosas y algunas bronquiectasias. No se demostró evidencia de fibrosis pulmonar. Ateromatosis aórtica y coronaria. Fracturas de cuerpos vertebrales dorsales. Nódulos tiroideos.